TC de tórax

Descripción de hallazgos:
Árbol tráqueo-bronquial principal permeable. Campos pulmonares sin imágenes de condensación ni nódulos sospechosos. Grandes vasos mediastínicos de trayecto y calibre normal. No se observa linfonodos mediastínicos aumentados de tamaño. No se observa derrame pleural. Corazón de tamaño normal. Esqueleto torácico sin lesiones destructivas.

Impresión:
Examen sin signos de diseminación torácica.